Informe de TC de tórax
Hallazgos: Árbol traqueo-bronquial principal, permeable. No se observa imágenes de condensación. En el segmento posterior del lóbulo superior derecho, se identifica un nódulo sólido triangular de 4 mm (imagen 132), con aspecto de linfonodo intrapulmonar. Se observa tres nódulos sólidos subpleurales menores de 5 mm, en lóbulo medio (Imagen 161), y en segmento apical (Imagen 165), e inferior (Imagen 221) del lóbulo inferior derecho. Se identifican 4 nódulos sólidos pericusurales izquierdos, el mayor de ellos de 4 mm (Imagen 151). Bandas atelectásicas en segmentos posteriores de ambos lóbulos inferiores. Leve enfisema paraseptal. No se identifica derrama pleural. Corazón de tamaño normal. Pericardio sin alteraciones. Grandes vasos mediastínicos de calibre y trayecto conservado. No se observa linfonodos mediastínicos aumentados de tamaño. Esqueleto torácico sin lesiones traumáticas ni infiltrativas evidentes.
Impresión: Pequeños nódulos pulmonares inespecíficos. Leve enfisema pulmonar,